Tomografía computada de tórax
Descripción de hallazgos: Árbol traqueo bronquial principal permeable. Grandes vasos mediastínicos de trayecto y calibre normal. Opacidades de relleno alveolar y bandas atelectásicas en ambos lóbulos inferiores, asociado a pequeños nódulos de hasta 5 mm. No se observa derrame pleural. Adenopatías de hasta 20mm en región pretraqueal inferior derecha, de hasta 11mm en región prevascular y de hasta 15mm. a nivel hiliar bilateral. Adenopatia supraclavicular bilateral mayor a derecha y adenopatia yugular baja bilateral. Corazón de tamaño normal. Placas de ateroma calcificadas en arco aórtico. Múltiples osteofitos en cuerpos vertebrales dorsales.
Impresión: Patrón de relleno alveolar multifocal y múltiples nódulos pulmonares asociados, puede ser de origen infeccioso pero no puede descartarse implantes secundarios dados los antecedentes clínicos. Adenopatías mediastínicas hiliares bilaterales supraclaviculares y cervicales inferiores. Bandas atelectásicas bibasales. Espondilosis dorsal. Ateromatosis cálcica de la aorta.